Informe de TC de tórax

Hallazgos:
Árbol traqueo-bronquial principal permeable. En relación a la cisura menor y con extensión hacia lóbulo medio persiste la lesión nodular pulmonar heterogénea, con áreas centrales hipodensas, tabiques parcialmente definidos en su interior y contornos algo lobulados, la cual no ha aumentado significativamente de tamaño (mide 24 mm). En el mediastino posterior, localizada entre el nacimiento de las venas pulmonares y del hiato esofágico, contactando la aorta descendente, el tercio inferior del esófago y la pared posterior de la aurícula derecha, se observa la lesión quística multitabicada y de contornos lobulados definidos ya conocida, la cual mide aproximadamente 58 x 59 x 93 milímetros en sus diámetro transverso, anteroposterior y longitudinal respectivamente, que no ha variado significativamente de tamaño. Esta lesión ha agregado mínima calcificación parietal en su aspecto lateral izquierdo. Leve enfisema pulmonar paraseptal y escaso centroacinar, de predominio en lóbulos superiores, observando una bulla apical derecha de hasta 28mm. No han aparecido otros nódulos pulmonares. No se observa focos de condensación. Gruesas bandas parenquimatosas de aspecto cicatricial - postquirúrgico en el pulmón derecho. No se observa derrame pleural. Pericardio sin alteraciones. Grandes vasos mediastínicos de calibre y trayecto conservados. Corazón de tamaño normal. No se observan linfonodos mediastínicos aumentados de tamaño. Esqueleto torácico sin lesiones infiltrativas.

Impresión:
Hallazgos compatibles con quiste hidatídico pulmonar derecho y del mediastino posterior, sin cambios significativos de tamaño. Enfisema pulmonar.